TOMOGRAFÍA COMPUTADA DE TÓRAX
HALLAZGOS: Arteria pulmonar y ramas principales permeables, sin defectos de llene sugerentes de trombos. Tronco de la arteria pulmonar de calibre normal, mide 24 mm. Cámaras cardíacas de tamaño normal, con una relación VD-VI menor a 1. Aorta torácica de calibre normal, permeable, sin evidencias de flap de disección. Linfonodos mediastínicos de tamaño normal. Vía aérea principal permeable. No se observa focos de condensación ni nódulos pulmonares sospechosos. No se observa derrame pleural ni neumotórax.
IMPRESIÓN DIAGNÓSTICA: AngioTC de tórax sin hallazgos patológicos.